Informe de TC de tórax

Descripción de hallazgos:
Tráquea y bronquios principales permeables. No se observan focos de condensación ni nódulos pulmonares. No se identifica derrame pleural ni pericárdico. Hernia de Bochdalek derecha, con contenido adiposo. Corazón de tamaño normal. Grandes vasos mediastínicos permeables y de calibre conservado. Linfonodos mediastínicos menores a 10 mm. Calcificaciones puntiformes bilaterales en las glándulas mamarias. No se observan lesiones óseas traumáticas ni destructivas.

Impresión:
Examen sin hallazgos patológicos.